TC de tórax

Descripción de hallazgos:
Árbol traqueo-bronquial principal permeable. Tubo de drenaje pleural izquierdo con extremo en el tercio superior del hemitórax, relacionado con leve derrame y parcialmente con un neumotórax. Ha disminuido el derrame a izquierda, sin embargo se observa signos de tabicación en la región inferior. Leve neumotórax izquierdo. Atelectasia completa del segmento lingular y de lóbulo superior izquierdo, y en menor medida también del lóbulo inferior izquierdo. Masa de partes blandas hiliar izquierda de similar tamaño. La lesión del LII es de mayor tamaño, actualmente mide 38 x 40 x 46 mm en sus principales diámetros. En el lóbulo superior derecho se observa aumento atenuación en vidrio esmerilado y opacidades lineales que impresionan en contexto de regresión parcial de un foco de condensación a este nivel. Las adenopatías paratraqueales inferiores, subaorticas, subcarinales, paraesofágicos y retrocrurales han disminuido de tamaño, actualmente de hasta 15 mm en su eje menor. Ha aparecido derrame pleural derecho, leve. Corazón de tamaño normal. Aorta y arteria pulmonar de calibre normal. Esqueleto torácico sin lesiones traumáticas ni infiltrativas evidentes.

Impresión:
Regresión parcial de foco de condensación del lóbulo superior derecho. Masa hiliar izquierda sin variaciones. La lesión del lóbulo inferior izquierdo ha aumentado de tamaño. Tiene aspecto de una masa en este control. Derrame pleural bilateral, moderado a derecha y leve a izquierda. Aspecto loculado a izquierda en la región inferior. Adenopatías mediastínicas y retrocrurales, de menor tamaño que en estudio previo.